TC de tórax
Hallazgos: Árbol traqueo bronquial principal permeable. Pulmones adecuadamente insuflados no se observan focos de condensación ni nódulos. Atelectasias subsegmentarias, bibasales. Corazón de tamaño normal. Grandes vasos mediastínicos de calibre y trayecto conservado. No se observan linfonodos aumentados de tamaño. Reservorio de quimioterapia sobre el músculo pectoral mayor izquierdo y catéter venoso con extremo distal en vena cava superior. Las lesiones óseas de aspecto infiltrativas con componente de partes blandas descritas en el examen previo persisten de similares características. No se identifica aparición de nuevas lesiones. Resto de examen sin cambios significativos.
Impresión: Compromiso óseo metástasico sin cambios significativos respecto al examen previo.